Informe de TC de tórax

Descripción de hallazgos:
Árbol traqueo-bronquial principal permeable, con algunas secreciones mucosas a la tráquea. El campo pulmonar derecho se encuentra parcialmente ocupado por derrame pleural, sin presencia de tabiques ni loculaciones., asociado engrosamiento difuso , de contornos lisos y realce con el medio de contraste de la pleura parietal Algunas atelectasias subsegmentarias. No se observan focos de condensación ni nódulos sospechosos. Corazón de tamaño normal. Leve derrame pericárdico. Grandes vasos mediastínicos de trayecto y calibre normales. Se observan algunos linfonodos mediastínicos prominentes, que en el espacio prevascular alcanzan hasta 10 mm. Otros más pequeños se identifican en la ventana aortopulmonar, subcarinal y pretraqueal derecho. También se observan múltiples linfonodos axilares que no superan los 10 mm en su eje menor. Esqueleto torácico sin lesiones.

Impresión diagnóstica:
Moderada cantidad de derrame pleural derecho que puede corresponder a un empiema